Tomografía computada de tórax

Hallazgos:
Tráquea y bronquios principales centrales permeables. Tubo traqueal bien situado. Como hallazgo del examen se observa extensa condensación que compromete prácticamente todo el lóbulo inferior derecho, parte del lóbulo medio y segmento posterior y apical del lóbulo superior derecho, con respeto del segmento anterior. El pulmón derecho se observa disminuido de volumen y el mediastino está desviado hacia el lado ipsilateral. No observo focos de necrosis. Discreto derrame pleural derecho. En el hemitórax izquierdo no se observan alteraciones. En el mediastino los grandes vasos presentan configuración y calibre conservado. Corazón de tamaño normal. En el territorio vascular pulmonar no se observan defectos de llene que sugieran tromboembolismo.

Impresión diagnóstica:
Extensa condensación y disminución de volumen pulmonar derecha.